Hallazgos:
Artefacto por movimiento respiratorio, que degrada la calidad de la imagen. Árbol traqueo-bronquial principal permeable. Leve engrosamiento de paredes bronquiales. No se observa focos de condensación ni nódulos sospechosos. Atelectasias subsegmentarias basales derechas. Superficies pleurales y pericardio sin alteraciones. Corazón de tamaño normal. Grandes vasos mediastínicos de trayecto y calibre normales. Linfonodos mediastínicos de tamaño normal. Esqueleto torácico sin lesiones traumáticas ni destructivas.

Impresión:
Examen torácico sin hallazgos patológicos.